INFORME DE TC DE TÓRAX
HALLAZGOS: Arbol traqueo bronquial principal permeable. Arquitectura pulmonar conservada. No se observa focos de condensación. Persisten nódulos de hasta 3 mm en LSI y LII (IM 46 y 51), sin cambios. No se observan nuevos nódulos. Superficie pleural y pericardio sin alteraciones. Corazón y grandes vasos a nivel del mediastino de calibre y trayecto normales. No se observa linfonodos mediastinicos aumentados de tamaño ni derrame pleural. Esqueleto torácico sin lesiones destructivas.
IMPRESIÓN: Pequeños nódulos pulmonares izquierdos, sin cambios.